TC DE TÓRAX
DESCRIPCIÓN DE HALLAZGOS: Vía aérea principal permeable. No se observa focos de condensación ni nódulos pulmonares. Tampoco se observa derrame pleural. Grandes vasos mediastínicos permeables y de calibre normal. Placas de ateroma parietales no calcificadas en aorta descendente. Corazón de tamaño normal. Calcificaciones en el anillo mitral y en arterias coronarias. No se observa derrame pericárdico. Tiroides con nódulos hipodensos bilaterales. No se observaron adenopatías. Sin lesiones óseas de carácter agresivo. Disminución de altura del cuerpo vertebral L1, de aspecto degenerativo.
IMPRESIÓN: Sin evidencia diseminación torácica. Nódulos tiroideos. Ateromatosis aórtica y coronaria.